Tomografía computada de tórax

Descripción de hallazgos:
Vía aérea principal permeable. Focos de relleno alveolar y vidrio esmerilado pequeños parcheados confluentes peribroncovasculares bilaterales, predominantemente en el lóbulo superior derecho. Bandas atelectásicas bibasales. No se observa derrame pleural. Grandes vasos mediastínicos de calibre conservado. Corazón de tamaño normal, no se observa derrame pericárdico. Calcificaciones coronarias. Linfonodos mediastínicos de tamaño normal. Algunos linfonodos axilares aumentados de tamaño, de morfología conservada. Sin lesiones óseas de carácter destructivo. Hepatoesplenomegalia. Drenaje biliar. Lesión focal esplénica redondeada hipodensa de 15 mm.

Impresión diagnóstica:
Focos de condensación y vidrio esmerilado bilaterales de predominio derecha, de aspecto inflamatorio - infeccioso.